TC DE TÓRAX

DESCRIPCIÓN DE HALLAZGOS:
Con respecto al estudio previo persiste la colección en el plano pleural izquierdo, que tiene un espesor actual de 27 mm aproximadamente, lo que representa una leve disminución con respecto al estudio previo, dicha colección presenta realce difuso de las paredes, liso, y edema del tejido adiposo subpleural, determina disminución de volumen del hemitórax izquierdo con elevación del hemidiafragma izquierdo asociada. El campo pulmonar izquierdo presenta atelectasia pasiva-compresiva y zonas de consolidación en relación al derrame recién descrito y bandas atelectásicas a nivel de la língula. Escasos focos de enfisema paraseptal y centrolobulillar a izquierda. Leve engrosamiento liso de los septos interlobulillares izquierdos. Campo pulmonar derecho bien expandido, sin áreas de consolidación, escasas opacidades en vidrio esmerilado nodulares en lóbulo superior derecho. Ganglios mediastínicos paratraqueales y en la región aortopulmonar, con diámetro inferior a los 10 mm. Corazón y vasos mediastínicos de calibre y trayecto normales.

IMPRESIÓN:
Colección pleural izquierda con características de empiema, de leve menor volumen con respecto a estudio previo. Atelectasia y focos de consolidación del parénquima pulmonar adyacente. Mínimo enfisema pulmonar, signos de bronquiolitis respiratoria.